Tomografía computada de tórax
Hallazgos: Árbol traqueobronquial principal permeable. No se observan focos de condensación. Múltiples nódulos calcificados de hasta 5 mm en ambos pulmones de predominio apical izquierdo, compatibles con granulomas. Engrosamiento pleuroapical izquierdo con leve dilatación bronquial cilíndrica y disminución de volumen del LSI asociado banda parenquimatosa paracisural de aspecto cicatricial. Algunas bandas atelectásicas subsegmentarias lingulares inferiores. No se observan otros nódulos mayores a 5 mm. Superficies pleurales y pericardio sin alteraciones. Corazón de tamaño normal. Placas calcificadas en arteria coronaria izquierda. Grandes vasos mediastínicos de trayecto y calibre normal. Algunas pequeñas placas calcificadas en arco aórtico y en arterias subclavias. Linfonodos mediastínicos menores de 10 mm, algunos calcificados. Esqueleto torácico sin lesiones de aspecto agresivo ni infiltrativo. Hemangioma de cuerpo vertebral de T4.
Impresión: Cambios descritos en lóbulo superior izquierdo atribuibles a secuelas de infección tuberculosa, sin signos de actividad. Leve ateromatosis calcificada aortocoronaria y de arterias subclavias.